TOMOGRAFÍA COMPUTADA DE TÓRAX
DESCRIPCIÓN DE HALLAZGOS: Examen técnicamente adecuado, con buena opacificación de la arteria pulmonar y sus ramas. No se observan defectos de llene en el árbol arterial pulmonar compatibles con trombos. Tronco de la arteria pulmonar de 35 mm de diámetro. Cámaras cardiacas de tamaño conservado, con relación VD/VI < 1. Calcificaciones coronarias. Grandes vasos mediastínicos de trayecto y calibre normales. Ateromatosis aórtica y de vasos supraaórticos. No se observan linfonodos mediastínicos ni axilares aumentados de tamaño. Superficies pleurales y pericardio sin alteraciones. Árbol traqueo-bronquial principal permeable, con leve engrosamiento parietal bronquial difuso. Pulmones adecuadamente insuflados, sin imágenes de condensación ni nódulos evidentes. Bandas atelectásicas subsegmentarias de ambos lóbulos inferiores. Esqueleto torácico sin lesiones infiltrativas evidentes. Alambres de esternotomía alineados y continuos.
IMPRESIÓN: Examen sin evidencias de tromboembolismo pulmonar. Dilatación del tronco de la arteria pulmonar. Ateromatosis aórtica, supraaórtica y coronaria.